Tomografía computada de tórax
Hallazgos: Tráquea y bronquios principales permeables, de calibre conservado. Campos pulmonares sin imágenes de condensación. No se identifican nódulos pulmonares sospechosos. Banda atelectásica basal izquierda. No se observa derrame pleural. Corazón de tamaño normal, sin derrame pericárdico. Grandes vasos mediastínicos de calibre y trayecto conservado. Persisten los linfonodos supraclaviculares de hasta 9mm, sin cambios. Así también se mantienen de similar tamaño los linfonodos retrocrurales bilaterales, que miden hasta 5 mm de diámetro menor. Dos nódulos tiroideos derechos hipodensos de 3 y 5 mm. Reservorio de quimioterapia en pared torácica izquierda, con el extremo de catéter situado en vena cava superior. Esqueleto óseo torácico sin evidencias lesiones destructivas.
Impresión: Control de Ca de colon, sin cambios respecto a estudio previo.